INFORME DE TC DE TÓRAX

HALLAZGOS:
Tráquea y bronquios principales permeables. No observo nódulos ni masas pulmonares. Hay múltiples atelectasias subsegmentarias en ambos lóbulos inferiores y de la língula. Derrame pleural bilateral, de leve cuantía. No observo adenopatías mediastínicas. La arteria pulmonar se ve dilatada a nivel del tronco alcanzando 3,3 cm, no se observa defectos de llene hasta el nivel segmentario. La aorta torácica es de calibre normal. Corazón de tamaño normal. No hay alteraciones pericárdicas. Esófago torácico de características tomográficas normales.

IMPRESIÓN DIAGNÓSTICA:
Sin evidencias de extensión intratorácica de su enfermedad de base. Mínimo derrame pleural bilateral. Hallazgos sugerentes de hipertensión pulmonar.